Tomografía computada de tórax

Antecedentes:
Hemangioendotelioma epiteloideo hepático, hernia diafragmática operada, esofagoyeyuno plastia. Se cuenta con tomografía de tórax de 2016.

Descripción de hallazgos:
Vía aérea principal permeable. No se observa focos de condensación. Bandas atelectásicas en lóbulo superior derecho, lóbulo medio y lóbulos inferiores, de aspecto crónico. Han aparecido algunos nódulos pulmonares sólidos bilaterales alrededor de 10), los de mayor tamaño a derecha en el segmento basal posterior del lóbulo inferior, de 7 mm y a izquierda en la língula de 5 mm, aunque estaban presentes en cortes de tomografía de abdomen de diciembre de 2017. No se observa derrame pleural. Grandes vasos mediastínicos de calibre conservado. Corazón de tamaño normal. No se observa derrame pericárdico. Linfonodos mediastínicos de tamaño normal. Signos de esófago - entero anastomosis. Esqueleto torácico sin lesiones destructivas o traumáticas.

Impresión diagnóstica:
Nódulos pulmonares bilaterales, no presentes en examen previo, de naturaleza indeterminada.